Tomografía computada de tórax
Hallazgos: Árbol tráqueo bronquial principal permeable. No se observa foco de condensación. Nódulos pulmonares (al menos seis) que miden entre 2 y 3 mm. Leve reticulado subpleural basal bilateral. Superficies pleurales y pericardio sin alteraciones. Corazón de tamaño normal. Grandes vasos mediastínicos de calibre y trayecto conservados. Aorta con pequeña placa calcificada en el cayado. No se observa linfonodos de tamaño superior a 10 mm. Esqueleto torácico sin lesiones líticas ni infiltrativas evidentes.
Impresión: Pequeños nódulos pulmonares inespecíficos. Ateromatosis aórtica.